Descripción de hallazgos:
En la región de la aorta ascendente se observan cambios postquirúrgicos con leve aumento de densidad del tejido adiposo mediastínico adyacente a la pared aórtica. No se observan imágenes actuales de disección en la aorta ascendente, cayado ni aorta descendente. Válvula tricúspide y senos coronarios de morfología conservada. Leve neumomediastino y gas en la pared anterior del tórax. No se visualizan colecciones. Corazón de tamaño normal. No se observa derrame pericárdico. Calcificaciones en las arterias coronarias. Arteria pulmonar con un diámetro de 2,3 cm. No se observan evidentes imágenes de tromboembolismo. Esófago de morfología y tamaño normal. Leve derrame pleural bilateral. Tráquea y bronquios principales permeables y de calibre conservado. No se observan nódulos pulmonares. Bandas lineales de aspecto atelectásico y condensación subpleural en los lóbulos inferiores.

Impresión diagnóstica:
Control disección aórtica operada. No se observan signos de complicación actual. Cambios postquirúrgicos. Neumomediastino. Leve derrame pleural bilateral y condensación atelectásica en lóbulos inferiores.